Hallazgos: Enfisema pulmonar visualizado y las bulas visibles no presentan variaciones significativas. El compromiso intersticial fibroso visible en estudio previo no ha aumentado en forma significativa. Persiste de similares características las áreas de panalización y bronquiectasias por tracción y el patrón reticular. El vidrio esmerilado de las bases permanece estable y no ha variado al comparar con estudio de mayo del 2010. Se han agregado algunos focos de aumento de densidad en vidrio esmerilado en las regiones medias especialmente visible en el pulmón izquierdo. No se observan focos de condensación pulmonar. Nódulos pulmonares bilaterales sin cambios de tamaño. No se observa derrame pleural. Grandes vasos de configuración y calibre conservado. Ateromatosis aórtica. Stent en el origen de la arteria subclavia izquierda. Corazón de tamaño normal. No se observan linfonodos mediastínicos aumentados de tamaño.
Impresión: Control de enfermedad pulmonar intersticial difusa con evidencias de fibrosis, que demuestra estabilidad en las lesiones fibrosas y en vidrio esmerilado en las regiones inferiores. Leve aumento de las opacidades pulmonares en vidrio esmerilado en las regiones medias. Nódulos pulmonares estables. Ateromatosis aórtica.